Hallazgos: Árbol traqueo-bronquial principal permeable. Signos de lobectomía inferior izquierda Pulmones sin imágenes de condensación. No se observan nódulos sospechosos. Persiste el engrosamiento difuso de la pleura parietal anterior izquierda de aspecto residual, sin cambios. Pericardio sin alteraciones. Corazón de tamaño normal. Grandes vasos mediastínicos de trayecto y calibre normales. No se observan linfonodos mediastínicos aumentados de tamaño. Esqueleto torácico sin lesiones traumáticas ni infiltrativas evidentes.
Impresión: Examen sin evidencia de recidiva o diseminación secundaria en el tórax.